TOMOGRAFÍA COMPUTADA DE TÓRAX

HALLAZGOS:
Árbol traqueo-bronquial principal permeable. Atelectasia de gran parte de los lóbulos inferiores. Engrosamiento liso de los septos interlobulillares y del intersticio axial, de mayor cuantía, asociado a áreas de vidrio esmerilado perihiliares bilaterales, no presentes en estudio previo. No se observa imágenes de condensación ni nódulos sospechosos. Atelectasia parcial del lóbulo inferior izquierdo, de mayor cuantía. Moderado derrame pleural bilateral, de mayor cuantía que en estudio previo, sin signos de complicación. Pericardio sin alteraciones. Corazón de tamaño normal. Grandes vasos mediastínicos de trayecto y calibre normales. Linfonodos mediastínicos levemente aumentados de tamaño hasta 11 mm en la región subaórtica. Esqueleto torácico sin lesiones traumáticas ni infiltrativas evidentes. Bocio nodular, sin cambios. Catéter venoso derecho, con extremo en vena cava superior, sin cambios. Se ha instalado una sonda enteral con extremo distal en duodeno.

IMPRESIÓN:
Derrame pleural moderado bilateral, de mayor cuantía. Signos de edema pulmonar. Atelectasia de lóbulos inferiores.